Tomografía computada de tórax
Descripción de hallazgos: Vía aérea principal permeable. No se observa focos de condensación, en particular, se han resuelto los pequeños focos de relleno alveolar de las bases. También se ha resuelto el vidrio esmerilado tenue perihiliar residual del examen anterior, sólo persisten algunas bandas parenquimatosas subpleurales lineales de predominio en lóbulos inferiores. No se identifica nódulos sospechosos. No se observa derrame pleural. Grandes vasos mediastínicos permeables y de calibre normal. Corazón de tamaño normal, sin derrame pericárdico. No se observa adenopatías mediastínicas. Esqueleto torácico sin lesiones destructivas.